TC de tórax

Hallazgos:
Tubo endotraqueal bien posicionado. Árbol bronquial principal permeable. Han disminuido los focos de condensación bilaterales, persistiendo en el segmento posterior del lóbulo superior izquierdo y en ambos lóbulos inferiores. Leve derrame pleural bilateral, sin variación significativa. No se observa neumotórax. Corazón de tamaño normal. Calcificaciones aorto-coronarias. Grandes vasos mediastínicos de calibre normal. Catéteres yugulares derechos con extremos distales en aurícula derecha y catéter venoso central derecho de inserción periférica, con extremo distal en vena cava superior, sin cambios. Pequeñas adenopatías prevasculares, pericardio-frénicas y de la cadena mamaria interna derecha, de hasta 8 mm. Sin mayores cambios. Sonda enteral avanzada hasta duodeno, sin cambios. Resto del examen sin variación significativa.

Impresión diagnóstica:
Disminución de la focos de condensación bilaterales. Leve derrame pleural bilateral, sin cambios. Ateromatosis aortocoronaria. Adenopatías prevasculares, y de la cadena mamaria interna derecha.